INFORME DE TC DE TÓRAX

ANTECEDENTES CLÍNICOS:
Obs síndrome paraneoplásico.

HALLAZGOS:
Tráquea y bronquios permeables. No se observan focos de condensación o nódulos mayores de 3 mm. Superficies pleurales normales. Aorta torácica y arteria pulmonar de calibre conservado. Corazón de tamaño normal. No se observan adenopatías hiliares o mediastínicas. Pequeña hernia hiatal por deslizamiento. Estructura ósea sin lesiones destructivas o infiltrativas.

IMPRESIÓN:
Examen sin hallazgos sugerentes enfermedad neoplásica en el tórax